TC de tórax
Hallazgos: Árbol traqueobronquial principal permeable. No se han agregado lesiones nodulares pulmonares sospechosas ni imágenes de condensación. Granulomas calcificados de 2 mm en el lóbulo inferior derecho. Bandas parenquimatosas de aspecto atelectásico en lóbulo superior derecho. Superficies pleurales y pericardio sin alteraciones. Corazón de tamaño normal. Grandes vasos mediastínicos de calibre y trayecto conservado. Troncos vasculares supraaórticos de calibre conservado. No se identifican linfonodos mediastínicos, hiliares ni axilares aumentados de tamaño. Timo de aspecto tomográfico habitual. No se identifican lesiones óseas de aspecto agresivo en el tórax. Cambios postquirúrgicos en las partes blandas del aspecto anterior del hombro derecho. Atrofia muscular del pectoral mayor. No se observan masas en relación a la zona quirúrgica evaluable.
Impresión diagnóstica: Control de sarcoma operado de partes blandas sin evidencias de diseminación torácica.